HALLAZGOS: Examen técnicamente adecuado, con buena opacificación de la arteria pulmonar y sus ramas. No se observan defectos de llene en el árbol arterial pulmonar compatibles con trombos. Tronco de la arteria pulmonar de 22 mm de diámetro. Cámaras cardiacas con relación VD/VI < 1. Grandes vasos mediastínicos de calibre y trayecto normales. Ateromatosis aórtica y de ramas supraaórticas. No se observan linfonodos mediastínicos aumentados de tamaño. Superficies pleurales y pericardio sin alteraciones. Árbol traqueo-bronquial principal permeable. Pulmones adecuadamente insuflados, sin imágenes de condensación ni nódulos sospechosos. Nódulo poligonal de 5 mm de la cisura derecha compatible con linfonodo. Finas atelectasias subsegmentarias bibasales. Escasos elementos de fibrosis en relación a gruesos osteofitos de los cuerpos vertebrales dorsales a derecha. Fracturas antiguas costales derechas bajas sin cambios.
IMPRESIÓN: Examen sin evidencias de tromboembolismo pulmonar.